Tomografía computada de tórax

Hallazgos:
Arbol traqueo-bronquial principal permeable. No hay imágenes de condensación. Opacidades de aspecto atelectásico bibasales y língula sin cambios. En este control persisten y son más evidentes que en estudio anterior las opacidades nodulares y nódulos bilaterales con atenuación en vidrio esmerilado. El más evidente de ellos se ubica en el segmento posterior del LSD ha aumentado de tamaño, mide 16 mm y medía 12 en el mismo eje. Además ha aparecido una imagen nodular pequeña en el LID (imagen 101). No se observa derrame pleural. Grandes vasos mediastínicos de tamaño normal. Aorta ascendente mide 28 mm, la descendente 20 y tronco de la arteria pulmonar 24 mm. Corazón de tamaño conservado. Linfonodo paracardíaco de igual tamaño que examen previo de 9 mm. Catéter subcutáneo en pared torácica anterior con extremo intraabdominal.

Impresión diagnóstica:
Nódulos en vidrio esmerilado de mayor tamaño que en examen previo. Adenopatía paracardíaca derecha sin cambios.